INFORME DE TC DE TÓRAX
HALLAZGOS: Engrosamiento de las paredes del árbol traqueobronquial con irregularidad de la tráquea superior. Áreas de relleno alveolar multifocales, algunas mal delimitadas, axiales y periféricas, cavitadas, con vidrio esmerilado y algunos nódulos centrolobulillares adyacentes, de menor extensión que en estudio previo, de predominio en lóbulo inferior izquierdo de hasta 37 mm. Se identifica otro foco de 27 mm en el segmento anterior del LSI y uno de menor tamaño en el segmento anterior del LSD. Imágenes retículo nodulares periféricas en las bases con escasas bronquiectasias por tracción en el LID. Superficies pleurales y pericardio sin alteraciones. Corazón de tamaño normal. Grandes vasos mediastínicos de calibre y trayecto normales, permeables. Linfonodos mediastínicos aumentados de tamaño, paratraqueal superior derechs, paratraqueal inferior izquierdo, de hasta 10 mm, hiliares bilaterales hasta 8 mm y retrocrural derecho de 11 mm. Nódulos tiroideos derechos, el mayor de 6 mm. Leve disminución de altura de cuerpos vertebrales dorsales inferiores.
IMPRESIÓN: Compromiso alveolar multifocal , algunas cavitadas, asociado a engrosamiento parietal de la vía aérea, en el contexto de enfermedad de base. Leves cambios fibróticos bibasales bilaterales. Linfonodos mediastínicos, hiliares y retrocrural aumentados de tamaño.